Informe de TC de tórax
Hallazgos: Tráquea y bronquios principales permeables, de calibre normal. Numerosos focos de condensación y en vidrio esmerilado de predominio periféricos y basales, con algunos signos sugerentes de organización (distribución peribroncovascular, discreta dilatación bronquial, disminución de volumen, patrón perilobulillar). No se identifica derrame pleural ni neumotórax. No se observa linfonodos mediastínicos mayores de 10 mm. Corazón de tamaño normal. Sin derrame pericárdico. Grandes vasos mediastínicos de trayecto y calibre normal. Placa parietal calcificada en arco aórtico. Esqueleto torácico sin lesiones infiltrativas ni traumáticas evidentes. Cambios degenerativos. Foco de enostosis en cuerpo vertebral T9. Esteatosis hepática.
Impresión diagnóstica: Hallazgos compatibles con neumonía multifocal, patrón tipico de neumonía por Covid-19 Esteatosis hepática.